Hallazgos:
Se logra adecuada opacificación de la arteria pulmonar y de sus ramas centrales. Persiste el defecto de llene la rama segmentaria medial del lóbulo medio, así como la atelectasia completa del mismo segmento. Tronco de la arteria pulmonar dilatada, mide 36 mm. Dudoso defecto de llene en rama del segmento apical del lóbulo superior derecho, con buen paso del contraste hacia distal, que impresiona corresponder a artefacto de flujo. Corazón aumentado de tamaño, con dilatación de ambas aurículas. Relación VD / VI menor de 1. Calcificaciones en el plano anular mitral. Aorta torácica ascendente dilatada, mide hasta 50 mm aproximadamente, con placas ateromatosas calcificadas. Troncos vasculares supraaórticos con algunas placas ateromatosas calcificadas. Como variante la arteria carótida común izquierda nace el tronco arterioso braquiocefálico. No se identifican linfonodos mediastínicos aumentados de tamaño. Pericardio sin alteraciones. Se ha agregado leve derrame pleural bilateral, mayor a derecha. Árbol traqueobronquial principal permeable. Engrosamiento bronquial bilateral, mayor en lóbulos inferiores. No se observan focos de condensación. Ha aumentado significativamente el engrosamiento de los septos, marcadamente más acentuado en el pulmón derecho. Se asocia a algunas áreas de atenuación en vidrio esmerilado, engrosamiento del plano cisural y menor representación de algunas ramas arteriales subsegmentarias del lóbulo superior derecho, lóbulo medio, lóbulo inferior derecho y del segmento basal posterior del lóbulo inferior izquierdo, hallazgo que puede estar dado por congestión. Bandas atelectásicas bibasales. Opacidad nodular de 8 mm en el segmento apicoposterior del lóbulo superior izquierdo (imagen 98), inespecífico. Fractura por aplastamiento del cuerpo vertebral de T12.

Impresión:
Defecto de llene en rama arterial segmentaria del lóbulo medio sugerente de tromboembolismo pulmonar de aspecto no reciente. Dilatación del tronco la arteria pulmonar, como signos de hipertensión pulmonar. Signos de edema pulmonar, que han aumentado significativamente respecto a estudio previo. Cardiomegalia, con dilatación de ambas aurículas. Derrame pleural bilateral leve. Ateromatosis aórtica y de vasos supraaórticos.